INFORME DE TC DE TÓRAX

HALLAZGOS:
Árbol traqueo-bronquial permeable. Pulmones bien insuflados. No se observan focos de condensación. No se observan nódulos sospechosos. Pequeña imagen nodular cisural izquierda (imagen 168) compatible con linfonodo pulmonar. Algunas áreas de enfisema paraseptal en lóbulos superiores. Superficies pleurales y pericárdicas sin alteraciones. Corazón de tamaño normal. Como variante anatómica se identifica arco aórtico bovino. Grandes vasos mediastínicos de calibre y trayecto normales. Aorta con placas de ateroma calcificadas e hipodensas en arco aórtico y porción descendente. Ligamento arterioso parcialmente calcificado. No se observan linfonodos mediastínicos aumentados de tamaño. Esqueleto torácico sin lesiones traumáticas ni infiltrativas.

IMPRESIÓN:
Estudio sin signos de diseminación intratorácica. Leve enfisema pulmonar Ateromatosis aórtica.